TC de tórax
Hallazgos: Rasgo de disección de aorta descendente con flap que inicia distal al origen de la arteria subclavia izquierda y se extiende hacia la aorta abdominal. El sitio de entrada se localiza también inmediatamente distal a la subclavia izquierda. Leve dilatación del segmento torácico comprometido por la disección, con diámetro máximo de 39 mm en tercio proximal de la aorta descendente. En el segmento torácico, tanto el lumen verdadero como el falso se observan permeables. Raíz aórtica de calibre normal. Aorta ascendente y arco proximal permeables, de calibre normal y sin alteración parietal significativa, miden 28mm y 27 mm respectivamente. Aorta descendente en su tercio medio mide 33 mm y 27 mm a nivel de la unión toracoabdominal. Troncos supraórticos de configuración habitual y calibre normal, permeables, no comprometidos por la disección. Arteria pulmonar de calibre normal y permeable. Corazón de tamaño normal, sin derrame pericárdico. No identifico adenopatías mediastínicas ni axilares. Vía aérea central permeable. Pulmones sin focos de condensación. Atelectasias subsegmentarias bibasales. Nódulos sólidos de 3 y 4 mm en lóbulo superior izquierdo y lóbulo medio (imágenes 119 y 170), inespecíficos. No se aprecia derrame pleural. Enfisema paraseptal leve y trazas de centroacinar, de predominio en lóbulos superiores. Aumento difuso de tamaño de la glándula tiroides. Pequeña hernia hiatal. No se identifican lesiones óseas de aspecto agresivo.
Impresión: Disección de aorta descendente (Standford B) que se extiende hacia la aorta abdominal (diámetro máximo 39 mm). Enfisema pulmonar leve. Bocio.